TOMOGRAFÍA COMPUTADA DE TÓRAX

HALLAZGOS:
Aorta descendente presenta un calibre de 35 mm previamente 32 mm. Endoprótesis aórtica que se extiende desde el cayado aórtico hasta el nivel del ostium de la vena pulmonar inferior izquierda, permeable, sin evidencias de fugas. A nivel del arco aórtico, fuera del margen de la prótesis, se observa un aneurisma completamente trombosado que mide hasta 93 mm de diámetro mayor, de mayor tamaño al comparar con estudios previos. El origen del tronco arterial braquiocefálico se encuentra permeable. El origen de la subclavia y carótida izquierdas están ocluídos, con flujo colateral que contrasta el lumen distal de la arteria subclavia y vertebral izquierdas. Aorta torácica tortuosa y con placas de ateroma algunas irregulares, parcialmente calcificadas, presentando una disminución de calibre por acodadura en su tercio distal de aproximadamente 9 mm con una dilatación post-estenótica que alcanza los 33 mm. No hay evidencias de hematomas ni disección. Tronco celíaco, arterias mesentéricas superior e inferior permeables. La arteria renal derecha permeable, de características habituales, la izquierda, en su tercio medio presenta un aspecto arrosariado compatible con displasia fibromuscular sin determinar estenosis significativa. Superficies pleurales y pericardio sin alteraciones. Corazón de tamaño normal. Ateromatosis coronaria. No se observa linfonodos mediastínicos mayores de 10 mm. Árbol tráqueo bronquial principal permeable. No se observan nódulos mayores de 6 mm. Nódulo paracisural derecho de 3 mm compatible con linfonodo, benigno. Quiste hepático, quiste de la cola del páncreas y adenoma suprarrenal izquierdo sin cambios.

IMPRESIÓN:
Control de endoprótesis de aorta torácica, sin evidencias de fuga activa, que ha presentado aumento de diámetro del segmento excluido. Area de estenosis en relación a Acodadura en al aorta torácica distal sin cambios significativos. Oclusión del origen de las arterias carótida y subclavia izquierda. Displasia fibromuscular de arteria renal izquierda. Ateromatosis aórto-coronaria. Resto del estudio sin cambios.